Informe de TC de tórax

Descripción de hallazgos:
Tráquea y bronquios principales permeables. En el parénquima pulmonar no observo nódulos ni masas sospechosas, focos de fibrosis cortical aislados, caracterizados por opacidad reticulares y bronquiectasias por tracción en ambas bases pulmonares y una banda retráctil parenquimatosa en lóbulo superior izquierdo. Corazón aumentado de tamaño. Aorta y arteria pulmonar de calibre normal. Linfonodos mediastínicos en ventana aorto pulmonar y paratraqueales inferiores, donde se encuentra el de mayor tamaño, alcanza un diámetro corto de 10 mm. No hay derrame pleural ni pericárdico. No observo neumotórax.

Impresión diagnóstica:
Pequeños focos corticales inespecíficos de fibrosis en lóbulos inferiores. Adenopatías mediastínicas paratraqueal, no confluente. Aorta con calcificación parietal del arco y la porción descendente.